TC de tórax

Descripción de hallazgos:
La aorta torácica tiene un diámetro de 36 mm. en segmento ascendente y 25 mm. en segmento descendente. No se demostró calcificaciones de la aorta ascendente. El arco aórtico y segmentos descendente presentan calcificación leve. Calcificación severa de los tres vasos coronarios. Corazón aumentado de tamaño. No se demostró contacto directo de estructuras cardiovasculares mayores a la pared posterior del esternón. Gruesa calcificación circunferencial en el origen de la arteria subclavia derecha. Tráquea y bronquios principales permeables, pulmones poco insuflados, con fenómenos atelectásicos basal posterior bilateral.

Impresión:
Ateromatosis aorto coronaria. Ausencia de calcificaciones en zona de canulación. Calcificación focal circunferencial en subclavia derecha.